Informe de TC de tórax

Hallazgos:
Árbol traqueo-bronquial principal permeable. No se observa imágenes de condensación. Pequeño nódulo sólido de 3 mm en segmento superior de lóbulo inferior derecho (imagen n° 153). No se observa nódulos de carácter sospechoso. Moderado enfisema centrolobulillar y paraseptal sustancial, con bulas de mayor tamaño en el lóbulo superior izquierdo. Superficies pleurales y pericardio sin alteraciones. Corazón de tamaño normal. Grandes vasos mediastínicos de calibre y trayecto conservado. No se observa adenopatías mediastínicas, hiliares ni axilares. Esqueleto torácico sin lesiones traumáticas ni infiltrativas evidentes.

Impresión:
Sa